INFORME DE TC DE TÓRAX

HALLAZGOS:
Árbol traqueo-bronquial principal permeable. No se observan focos de condensación. Nódulos pulmonares de 4 mm en el segmento anterior del lóbulo superior derecho (imagen 125), de 4 mm en el segmento lateral del lóbulo medio (imagen 180), y otro de 5 mm en el segmento superior del lóbulo inferior derecho (imagen 150). Nódulo de 9 mm adyacente a la cisura mayor derecha, posiblemente corresponde a un linfonodo. No se observa derrame pleural ni neumotórax. Superficie pericárdica sin alteraciones. Corazón de tamaño normal. Grandes vasos mediastínicos de calibre y trayecto normales. No se observan linfonodos mediastínicos aumentado de tamaño. Fractura del noveno arco costal posterior izquierdo.

IMPRESIÓN:
Fractura del noveno arco costal izquierdo. Nódulos pulmonares de naturaleza indeterminada.